Tomografía computada de tórax
Antecedentes clínicos: Shock séptico pulmonar (influenza AH1N1), Síndrome inflamatorio persistente. Se compara con estudios anteriores.
Hallazgos: Árbol traqueobronquial principal permeable. Tubo endotraqueal a 44 mm de la carina. Ha aumentado significativamente de condensación en lóbulos inferiores. En el resto del parénquima se observa aumento de densidad de los focos de condensación de focos de condensación y las áreas en vidrio esmerilado parcheadas peribroncovasculares, sin embargo tienen similar distribución. Tubo de pleurostomía con extremo distal en región apical anterior derecha. Derrame pleural derecho marginal. Corazón y grandes vasos mediastínicos sin cambios. No se observa linfonodos mediastínicos aumentados de tamaño. Dos catéteres venosos yugulares izquierdos, uno con extremo distal en vena cava superior y el segundo acodado con extremo distal insinuado en vena subclavia izquierda. Sonda enteral con extremo distal en estómago.
Impresión: Aumento de focos de condensación y vidrio esmerilado bilateral, mayor en los lóbulos inferiores. Derrame pleural marginal derecho. Catéter venoso yugular izquierdo acodado.